Tomografía computada de tórax
Descripción de hallazgos: Tráquea y bronquios principales permeables. Numerosos nódulos pulmonares, que han disminuido de tamaño con respecto a estudio previo, de modo de ejemplo: Nódulo en el LID mide 6 mm vs 10 mm en estudio previo (imagen 117). Nódulo en LID mide 4 mm vs 6 mm en estudio previo (imagen 96). Nódulo en segmento superior del LID mide 4 mm vs 6 mm en estudio previo (imagen 57). No observo nódulos pulmonares nuevos. En el mediastino no se evidencian masas ni adenopatías. No hay derrames pleural, ni pericárdico. Corazón y vasos de mediastino de calibre y trayecto normal, calcificaciones de arterias coronarias. Importantes cambios degenerativos de la columna dorsal, no se demostró lesiones óseas destructivas. Reservorio de quimioterapia en pared torácica superior derecha con extremo distal del catéter en vena cava superior.
Impresión: Control de enfermedad neoplásica diseminada, que muestran disminución de tamaño de nódulos pulmonares. Resto sin variación significativa.